Tomografía computada de tórax
Hallazgos: El parénquima pulmonar presenta un tenue patrón reticular intralobulillar, subpleural en ambos lóbulos inferiores, asociado a la presencia de panalización en la misma distribución y más escasamente a nivel subpleural del lóbulo ápico-posterior izquierdo. No se observan focos de condensación ni nódulos. La tráquea y los bronquios principales están permeables, de calibre normal. Se observa leve derrame pleural a izquierda y laminar a derecha. Grandes vasos mediastínicos de calibre normal. La arteria pulmonar mide 24 mm. Calcificaciones parietales aórticas y de arterias coronarias. No se observan adenopatías mediastínicas, hiliares ni parietales. Corazón de tamaño normal, con escaso contenido líquido pericárdico. Hernia hiatal, con ascenso del fondo y parte del cuerpo gástrico. Aplastamientos vertebrales y fracturas costales y escapular derecha antiguas. Artropatía gleno-humeral derecha. Catéter venoso central con extremo en vena cava superior.
Impresión: Enfermedad intersticial pulmonar con patrón UIP, en etapa inicia. Leve derrame pleural bilateral y pericárdico. Hernia hiatal. Aplastamientos vertebrales y fracturas costales y escapular derecha antiguas. Artropatía gleno-humeral derecha. Ateromatosis cálcica aorto-coronaria.